Tomografía computada de tórax
Hallazgos: Árbol traqueo bronquial principal permeable. Parénquima pulmonar de estructura normal, sin focos de condensación Dos nódulos pulmonares del segmento medial del LII de 3 mm cada uno. Superficie pleural y pericardio sin alteraciones. Grandes vasos mediastínicos sin alteraciones. Linfonodos mediastínicos de tamaño normal. Esqueleto toráxico sin alteraciones. Espondilosis dorsal.
Impresión: Diminutos nódulos pulmonares de aspecto indeterminado.